Informe de TC de tórax

Hallazgos:
Tráquea y bronquios permeables de calibre conservado. En el parénquima se observa un aumento difuso de densidad en vidrio esmerilado del parénquima, que compromete dos tercios superiores, asociado a opacidades lineales y bandas parenquimatosas de predominio central, peribrocovascular. Pequeño foco atelectásico y condensación en el lóbulo superior izquierdo. No se observa derrame pleural. Grandes vasos mediastínicos de trayecto y calibre conservado. Corazón de tamaño normal. Pericardio sin alteraciones. Linfonodos hiliares y mediastínicos de tamaño normal. No se observa adenopatías supraclaviculares o axilares. No se observa lesiones óseas destructivas.

Impresión diagnóstica:
Hallazgos tomográficos de enfermedad pulmonar difusa. En el diagnóstico diferencial se sugiere considerar compromiso infeccioso atípico, neumonia eosinófila, Vasculitis. Según antecedentes podría también mencionarse una reacción adversa a medicamentos.